Hallazgos:
Tráquea y bronquios principales permeables. No se identifica nódulos sospechosos ni condensación pulmonar. Superficies pleurales sin alteraciones. Corazón levemente aumentado de tamaño pericardio sin alteraciones. Grandes vasos mediastínicos de calibre conservado, permeables. El tronco de la arteria pulmonar mide 29 mm. Se observa placas de ateroma calcificadas en aorta torácica, ramas supraaórticas y arterias coronarias. No se visualiza linfonodos mediastínicos aumentado de tamaño. Se identifica linfonodos axilares izquierdos aumentados de tamaño, miden hasta 11 mm. Tiroides levemente aumentada de tamaño, sin nódulos. Pequeña hernia hiatal por deslizamiento.

Impresión:
Adenopatías axilares izquierdas, inespecíficas. Cardiomegalia leve. Ateroesclerosis aorto-coronaria. Hernia hiatal.